Tomografía computada de tórax
Hallazgos: Arbol traqueo-bronquial principal permeable. Pulmones adecuadamente insuflados. Leve derrame pleural bilateral mayor a derecha. Pequeñas condensaciones de aspecto atelectásico bibasales. Leve engrosamiento bronquial, de septos interlobulillares en las bases y de las cisuras. No se observan nódulos pulmonares mayores a 2 mm. Pericardio sin alteraciones. Corazón de tamaño normal alto. Grandes vasos mediastínicos de trayecto habitual. El tronco de la arteria pulmonar mide hasta 29 mm, la aorta ascendente 34 mm y la aorta descendente 23 mm. Placas calcificadas parietales en el arco aórtico. No se observa linfonodos mediastínicos aumentados de tamaño. Esqueleto torácico sin alteraciones significativas.
Impresión: Signos de edema intersticial. Leve derrame pleural bilateral asociado a condensaciones bibasales de aspecto atelectásico. Ateromatosis calcificada del arco aórtico. Leve cardiomegalia.